Tomografía computada de tórax
Descripción de hallazgos: Árbol tráqueo-bronquial principal permeable. Pulmones bien insuflados, sin sombras de condensación ni nódulos. Enfisema paraseptal y centroacinar difuso, de predomino superior y posterior, con zonas de aumento de la atenuación en vidrio esmerilado y reticulo intralobulillar con bronquiolectasias, esto ultimo indicando presencia de fibrosis. No se observa derrame pleural. Linfonodos mediastínicos de hasta 7 mm, en localizaciones prevasculares, pretraqueales, aortopulmonares y paracardiacos; algunos de ellos se encuentran densamente calcificados. Corazón de tamaño normal. Calcificaciones de arterias coronarias Grandes vasos mediastínicos de trayecto y calibre normal. Calcificaciones parietales aórticas. Incidentalmente se identifica prominencia del lóbulo caudado con atrofia del lóbulo derecho y muesca posterior del lóbulo derecho, además de prominente circulación gastroesofagica.
Impresión diagnóstica: Enfisema pulmonar asociado a zonas de fibrosis pulmonar cortical. Signos de daño hepatico cronico. Ateromatosis calcica aortica y coronaria.